Tomografía computada de tórax

Descripción de hallazgos:
Bandas atelectásicas en ambos lóbulos inferiores, lóbulo medio y língula. No se observa signos sugerentes de fibrosis pulmonar. El árbol tráqueo bronquial principal se observa permeable. Las estructuras vasculares mediastínicas no presentan alteraciones. Cámaras cardíacas de tamaño normal. No se observa linfonodos mediastínicos aumentados de tamaño.